TC de tórax
Hallazgos: Árbol tráqueo-bronquial principal permeable. Secreciones en la traquea. Persisten las múltiples opacidades irregulares y nódulos pulmonares, sin cambios significativos. Derrame pleural bilateral de moderada cuantía que ha aumentado respecto a control previo. Atelectasia pasiva casi total de lóbulos inferiores, lóbulo medio y língula.. No se observa linfonodos mediastínicos aumentados de tamaño. Corazón de tamaño normal. Grandes vasos mediastínicos de trayecto normal. Catéter venoso central yugular interno izquierdo con extremo en vena cava superior.
Impresión: Persistencia de opacidades pulmonares nodulares, sin cambios significativos. Derrame pleural bilateral de mayor cuantía que en examen anterior. Atelectasia en lóbulos inferiores, medio y língula.